Tomografía computada de tórax

Descripción de hallazgos:
En el territorio vascular pulmonar no se observan defectos de llene que sugieran tromboembolismo. La arteria pulmonar y sus ramas principales presentan calibre normal. La relación VD-VI es normal, menor de 1. En el parénquima no se observan focos de condensación. Opacidades lineales de aspecto residual en la región anterior del hemitórax derecho. No se observa derrame pleural. Linfonodos mediastínicos de tamaño conservado.

Impresión:
Examen sin hallazgos sugerentes de tromboembolismo pulmonar aguda o crónico.